Antecedentes: Baja de peso, sospecha de neoplasia oculta.
Descripción de hallazgos: Vía aérea principal permeable. No se observa focos de condensación ni nódulos pulmonares de carácter sospechoso. Banda atelectásica en el lóbulo medio. Superficie pleural lisa, sin derrame. Nódulos tiroideos bilaterales, los de mayor tamaño a derecha. Grandes vasos mediastínicos permeables y de calibre normal. Corazón de tamaño normal, no se observa derrame pericárdico. Linfonodos hiliares y mediastínicos normales. Múltiples pequeñas lesiones hipodensas en el esqueleto axial, no se observa fracturas.
Impresión: Nódulos tiroideos. Pequeñas lesiones óseas múltiples hipodensas del esqueleto axial, inespecíficas.